TC de tórax
Hallazgos: Examen técnicamente adecuado, con buena opacificación de la arteria pulmonar y sus ramas. No se observan defectos de llene en el árbol arterial pulmonar hasta nivel segmentario sugerentes de trombos. Tronco de la arteria pulmonar de 33 mm de diámetro. Destaca aumento de calibre de las arterias pulmonares sin segmentarias y subsegmentarias. Leve aumento de tamaño cardíaco a expensas de ambas cámaras, sin signos de sobrecarga ventricular derecha. No se observan adenopatías mediastínicas. Ateromatosis cálcica de troncos supraaórticos, aorta y arterias coronarias. Tráquea aumentada de calibre lateralizada a derecha. Bronquiectasias y bronquiolectasias por tracción bilaterales difusas. Imágenes de retículo y panalización bilaterales con gradiente ápico basal, hiliares en el lado bilateral determinando patrón en mosaico. No se delimitan focos de condensación. Tampoco hay derrame pleural ni neumotórax. Esqueleto óseo sin lesiones de aspecto infiltrativo. Hallazgos: Examen sin evidencia de tromboembolismo pulmonar hasta nivel segmentario bilateral. Signos de hipertensión pulmonar. Enfermedad pulmonar difusa con elementos de fibrosis, compatible con patrón IUP. Cardiomegalia global, sin signos de sobrecarga ventricular derecha. Ateromatosis cálcica de troncos supraaórticos, aorta y arterias coronarias.